Informe de TC de tórax

Descripción de hallazgos:
Se logra adecuado contraste a nivel de arteria pulmonar y ramas segmentarias. Se observan defectos de llene compatible con trombos en la arteria interlobar derecha, extendiéndose a las ramas para los segmentos superior y basales posterior, lateral y medial del LID. Otro pequeño en arteria del lóbulo medio. Arterias del segmento posterior y apical del LSD también comprometidas. A izquierda s observan defectos de llene comprometiendo la arteria interlobar, segmento basal posterior del LID, superior del LID, arteria lingular superior y para el segmento anterior del lóbulo superior. Arteria pulmonar a nivel de la bifurcación de calibre normal. Cámaras cardiacas de tamaño normal, sin desviación de septo y con relación VD/VI menor a 1. Árbol tráqueo-bronquial principal permeable. Grandes vasos mediastínicos de trayecto y calibre normal. Pulmones bien insuflados, sin imágenes de condensación ni nódulos. No se observa derrame pleural. No se observa linfonodos mediastínicos aumentados de tamaño.

Impresión diagnóstica:
Tromboembolismo pulmonar multisegmentario para las ramas descritas, sin signos de sobrecarga del ventrículo derecho.